Informe de TC de tórax
Hallazgos: Tráquea y bronquios de calibre normal, permeables. Nódulos indeterminados de 2 mm en segmento lateral del lóbulo medio y de 3 mm en segmento lingular del lóbulo superior izquierdo . No evidencian variación de tamaño respecto del control previo. Granuloma calcificado en lóbulo inferior izquierdo. No se han agregado lesiones nodulares pulmonares ni áreas de condensación. Atelectasia subsegmentaria en lóbulo medio y língula, sin cambios. Superficies pleurales normales. Corazón de tamaño normal. Arteria pulmonar de leve mayor diámetro que mide 32 mm, sin cambios. Aorta de calibre normal, elongada, con placas de ateroma parcialmente calcificadas en las paredes. Calcificaciones en origen de troncos vasculares supraaórticos que no determinan área de estenosis significativas. No se identifican adenopatías en el mediastino. Linfonodo pericardiofrénica de 4 mm, sin cambios. pequeña hernia hiatal. Glándula tiroides aumentada difusamente de volumen sin variación. No se han agregado lesiones óseas. Persisten cambios degenerativas de la columna dorsal.
Impresión: Control Ca gástrico. Pequeños nódulos pulmonares estables. No hay variaciones significativas respecto del examen previo.